Tomografía computada de tórax

Descripción de hallazgos:
Árbol traqueo-bronquial principal permeable. Nódulos alargados de 8 y 10 mm, en segmento lingular inferior (imagen 218 y 239), sin cambios. Opacidades nodulares poco delimitadas (2) de 8 mm cada una en lóbulo inferior derecho (imagen 148 y 155), sin cambios. Atelectasia cicatricial del segmento superior del lóbulo inferior izquierdo asociada a bronquiectasias. Enfisema pulmonar. Quistes de espacio aéreo en pulmón izquierdo. Bula de 3 cm en relación a cisura mayor izquierda. Leve engrosamiento pleural apical bilateral de aspecto residual. Corazón de tamaño normal. Grandes vasos mediastínicos de trayecto y calibre normales. Dilatación de arteria bronquial izquierda. No se observan linfonodos mediastínicos aumentados de tamaño. Esqueleto torácico sin lesiones traumáticas ni infiltrativas evidentes. Espondilosis dorsal. Reservorio de quimioterapia en tercio superior de pared torácica derecha con extremo distal en vena cava superior.

Impresión diagnóstica:
Nódulos pulmonares sin cambios significativos con respecto a examen previo. Leve enfisema pulmonar. Cicatriz parenquimatosa del lóbulo inferior izquierdo.